TOMOGRAFÍA COMPUTADA DE TÓRAX
HALLAZGOS: Árbol tráqueo bronquial principal permeable. Ha aparecido un extenso engrosamiento del intersticio pulmonar axial y periférico, bilateral, algo mayor a derecha, compatible con edema. Focos parcheados aislados en vidrio esmerilado, más notorio en la base derecha. Micronódulos centrolobulillares y algunas imágenes en árbol en brote de distribución multisegmentaria. No se observan focos de condensación. Leve enfisema paraseptal de ambos lóbulos superiores, sin cambos. Derrame pleural bilateral, moderado a derecha y leve a izquierda. Grandes vasos mediastínicos de trayecto y calibre normales. Catéter venoso central con su extremo distal en vena cava superior. Ateromatosis cálcica en arco aórtico y arterias coronarias. Corazón de tamaño normal. Mínimo derrame pericárdico. Linfonodos mediastínicos de tamaño normal. Nódulo tiroídeo izquierdo de 12mm.
IMPRESIÓN DIAGNÓSTICA: Signos de edema pulmonar. Micronódulos centrolobulillares y algunas imágenes en árbol en brote que pueden estar en el contexto de edema, sin embargo en el contexto clínico del paciente, no se puede descartar una bronquiolitis infecciosa agregada. Derrame pleural bilateral. Mínimo derrame pericárdico. Leve enfisema paraseptal de ambos lóbulos superiores. Ateromatosis cálcica en arco aórtico y arterias coronarias.